Hallazgos: En el esófago proximal se observa de paredes discretamente engrosadas y con estructuras vasculares submucosas prominentes, coincidiendo con el segmento estenótico descrito en examen EED previo. Árbol traqueo-bronquial principales permeables. Pulmones adecuadamente insuflados. No se observan imágenes de condensación. No se observan nódulos pulmonares mayores a 4 mm. No se observa derrame pleural. Superficie pleurales y pericardio sin lesiones Corazón de tamaño normal. Ateromatosis aortica y vasos supra-aorticos. Calcificación de la válvula mitral Grandes vasos mediastínicos de trayecto y calibre normales. No se observan linfonodos mediastinicos ni supraclaviculares aumentados de tamaño Esqueleto sin alteraciones traumáticas ni infiltrativas
Impresión: Engrosamiento parietal del esófago proximal, con discreta prominencia vascular submucosa. Ateromatosis cálcica aortica